Tomografía computada de tórax
Descripción de hallazgos: Árbol traqueo-bronquial principal permeable. Pulmones adecuadamente insuflados, no se observa imágenes de condensación. Regresión de nódulo previamente descrito en segmento lingular. Actualmente se observa como una tenue opacidad lineal. Nódulos en vidrio esmerilado del segmento apical del LSD sin cambios. Nódulo calcificado de 4 mm en segmento apical del LSD (imagen 57). No han aparecido nuevos nódulos. Superficies pleurales y pericardio sin alteraciones. Corazón de tamaño normal. Grandes vasos mediastínicos de trayecto y calibre normales. Se observan linfonodos mediastínicos levemente aumentados de tamaño, el mayor de ellos paratraqueal derecho de 10 mm. Esqueleto torácico sin lesiones traumáticas ni infiltrativas evidentes. Espondilosis dorsal. Nódulo tiroideo izquierdo parcialmente calcificado similar a estudio previo. Reservorio de quimioterapia en región pectoral derecha con extremo distal en aurícula derecha.
Impresión: Regresión de nódulo pulmonar lingular. Resto del examen se mantiene sin cambios respecto a estudio previo.